INFORME DE TC DE TÓRAX
DESCRIPCIÓN DE HALLAZGOS: Examen técnicamente adecuado, con buena opacificación de la arteria pulmonar y sus ramas. No se observan defectos de llene en el árbol arterial pulmonar compatibles con trombos. Tronco de la arteria pulmonar de 26 mm de diámetro. Cámaras cardiacas de tamaño conservado, con relación VD/VI < 1. Grandes vasos mediastínicos de calibre y trayecto normales, con placas de ateromas calcificadas en el arco aórtico, origen de los vasos supraaórticos y en las arterias coronarias. No se observan linfonodos mediastínicos aumentados de tamaño. Superficies pleurales y pericardio sin alteraciones. Árbol traqueo-bronquial principal permeable. No se identifican imágenes de condensación ni nódulos de carácter sospechoso. Bandas atelectásicas subsegmentarias en la língula y en el lóbulo inferior izquierdo. Esqueleto torácico sin lesiones traumáticas ni infiltrativas evidentes. Adenopatías axilares izquierdas, de hasta 17 mm en el eje corto. Presencia de gas en la vía biliar intra y extrahepática.
IMPRESIÓN: Examen sin evidencias de tromboembolismo pulmonar. Ateromatosis aortocoronaria. Adenopatías axilares izquierdas. Aerobilia.